Descripción de hallazgos:
Árbol traqueo-bronquial principal permeable. Pulmones adecuadamente insuflados, sin imágenes de condensación. Persiste el nódulo 4 mm en el segmento basal posterior del LII (imagen 211), sin cambios. Nódulo calcificado en el LSD de aspecto benigno, sin cambios. Superficies pleurales y pericardicas sin alteraciones. Corazón de tamaño normal. Grandes vasos mediastñinicos de tamaño y calibre conservados. No se observan adenopatías mediastínicas aumentadas de tamaño. Esqueleto torácico sin lesiones traumáticas ni infiltrativas evidentes.

Impresión:
Estudio sin hallazgos de diseminación torácica de su enfermedad de base.